HALLAZGOS:
Árbol traqueo-bronquial principal permeable. Banda parenquimatosa apical derecha asociado a bronquiectasias y calcificaciones, de aspecto cicatricial. Pulmones sin imágenes de condensación. Múltiples opacidades nodulares y micronodulares centrolobulillares, bilaterales dispersas, de predominio en las bases pulmonares, algunos presentan halo de vidrio esmerilado periférico. Superficies pleurales y pericardio sin alteraciones. Corazón de tamaño normal. Grandes vasos mediastínicos de trayecto y calibre normales. No se observa linfonodos mediastínicos aumentados de tamaño. Fractura por insuficiencia en el cuerpo vertebral L1. Reservorio de quimioterapia subcutáneo pectoral derecho con catéter con extremo distal en vena cava superior. Disminución difusa de la densidad hepática, compatible con esteatosis.

IMPRESIÓN DIAGNÓSTICA:
Patrón nodular centrolobulillar bilateral de aspecto inflamatorio - infeccioso, que puede estar en contexto de infección fúngica. Fractura por insuficiencia de L1.